Hallazgos:
Árbol tráqueo bronquial principal permeable. En el parénquima pulmonar no observo nódulos focos de condensación ni tampoco signos de compromiso intersticial. No hay derrame pleural ni pericárdico. No observo adenopatías mediastínicas. Aorta y arteria pulmonar de calibre normal.

Impresión:
Examen sin hallazgos de significado patológico.